Tomografía computada de tórax
Hallazgos: Vía aérea principal permeable. Secreciones en bronquio principal derecho. Bronquiectasias varicosas y bronquiolectasias bilaterales en lóbulos superiores y lóbulo medio, asociadas a engrosamiento pleural, de aspecto secuelar, con disminución de volumen de dichos lóbulos. No se observa focos de condensación ni nódulos pulmonares sospechosos. Nódulo calcificado de 3 mm (imagen 158) en segmento basal posterior izquierdo, benigno. Leve derrame pleural bilateral. Corazón muy aumentado de tamaño, con dilatación biauricular. Calcificación de arterias coronarias. Leve derrame pericárdico. Grandes vasos mediastínicos de calibre conservado. Ateromatosis aórtica y de vasos supraaórticos, con elongación de estos últimos. No se identifica linfonodos mediastínicos, hiliares ni axilares aumentado de tamaño. Esqueleto torácico sin lesiones de aspecto agresivo. Cambios degenerativos en columna multisegmentarios, con disminución de altura cuerpos vertebrales T12 y L1. Cambios degenerativos en articulación glenohumeral y en articulación acromioclavicular derecha. Mastectomía bilateral. Ascitis leve. Imagen nodular parcialmente visible que presenta captación del medio de contraste en riñón derecho, de 13 mm.
Impresión diagnóstica: Cambios secuelares en lóbulos superiores y lóbulo medio. Leve derrame pleural bilateral. Cardiomegalia, con severa dilatación biauricular. Leve derrame pericárdico. Ateromatosis aortocoronaria. Nódulo renal derecho, de naturaleza indeterminada. Ascitis leve.